TC de tórax

Hallazgos:
Examen técnicamente adecuado, con buena opacificación de la arteria pulmonar y sus ramas. No se observan defectos de llene en el árbol arterial pulmonar compatibles con trombos. Tronco de la arteria pulmonar de calibre aumentado, mide 36 mm. Cámaras cardíacas aumentadas de tamaño, a expensas de las cavidades derechas. Superficies pleurales y pericardio sin alteraciones. Dilatación de la aorta ascendente de hasta 43 mm, sin cambios respecto de estudios previos. Ateromatosis cálcica aórtica. No se observa linfonodos mediastínicos aumentados de tamaño. Árbol traqueo-bronquial principal permeable. Pulmones adecuadamente insuflados. Bandas atelectásicas bibasales. Esqueleto torácico sin lesiones destructivas.

Impresión:
Examen sin evidencia de tromboembolismo pulmonar. Dilatación de cavidades cardiacas derechas y de la arteria pulmonar, hallazgos que pueden estar en contexto de hipertensión pulmonar. Dilatación de aorta ascendente. Ateromatosis aórtica.